Tomografía computada de tórax
Antecedentes clínicos: Artritis reumatoide, inicio reciente de Metotrexato, crépitos en base derecha. No se cuenta con tomografías previas.
Hallazgos: Vía aérea principal permeable. Leve dilatación bronquial cilíndrica en el lóbulo medio y, en menor medida, en los lóbulos inferiores. Enfisema paraseptal sustancial. No se observa focos de condensación. Vidrio esmerilado peribroncovascular y periférico en el lóbulo inferior derecho, principalmente en los segmentos basales, asociado a mínima dilatación bronquiolar. Estos mismos hallazgos son mínimos en el segmento basal posterior del lóbulo inferior izquierdo. Varios nódulos pulmonares sólidos bilaterales de distribución aleatoria, de hasta 7 mm. Atelectasia en banda en el segmento medial del lóbulo medio. No se observa derrame pleural ni pericárdico. Grandes vasos mediastínicos de calibre normal. Calcificaciones parietales en el arco aórtico. Corazón de tamaño normal. Calcificación del anillo mitral. No se observaron adenopatías según de tamaño. Hernia hiatal por deslizamiento. Sin lesiones óseas de carácter agresivo. Pequeña imagen densa en el lumen del fondo vesicular, que puede corresponder a cálculo. Disminución difusa de la densidad hepática, compatible con esteatosis.
Impresión: Algunas bronquiectasias bilaterales. Vidrio esmerilado basal a derecha, que puede ser origen inflamatorio o traducir enfermedad pulmonar intersticial inicial. Se sugiere controlar. Nódulos pulmonares bilaterales de naturaleza indeterminada. Enfisema pulmonar. Ateromatosis aórtica. Hernia hiatal.